HALLAZGOS:
Árbol traqueo-bronquial principal permeable. Leve enfisema centrolobulillar y periférico de predominio en los lóbulos superiores. Bula enfisematosa en segmento ápico-posterior del lóbulo superior izquierdo. No se observan imágenes de condensación. Atelectasias subsegmentarias bibasales. No se observan nódulos sospechosos. Superficies pleurales y pericardio sin alteraciones. Corazón de tamaño normal. Ateromatosis cálcica de arco aórtico, aorta ascendente y troncos supraaórticos de calibre y trayecto conservado. Resto de grandes vasos mediastínicos sin alteraciones. No se observa linfonodos mediastínicos aumentados de tamaño. Aumento de tamaño difuso de la glándula tiroides. Cambios degenerativos multisegmentarios en columna dorsal.

IMPRESIÓN:
Examen sin hallazgos de diseminación de su patología de base. Enfisema pulmonar. Ateromatosis cálcica aórtica. Bocio leve.